TC de tórax

Antecedentes:
Demencia rápidamente progresiva. Abuso de anfetaminas. Baja de peso 20 kg en 5 meses.

Descripción de hallazgos:
Examen limitado por artefacto movimiento respiratorio. Vía aérea principal permeable. Secreciones en el lumen de la tráquea. No se observa imágenes de condensación. Bandas atelectásicas bibasales. Nódulos pulmonares en el lóbulo medio, con aspecto de linfonodos intrapulmonares. No se observa nódulos de morfología sospechosa. Superficies pleurales sin alteraciones, pericardio fino. Corazón de tamaño normal. Grandes vasos mediastínicos permeables. Tronco arterial pulmonar de 27 mm. Ateromatosis aorto-coronaria y de troncos supraaórticos. No se observa linfonodos mediastínicos aumentado de tamaño. Tiroides aumentada de tamaño de forma difusa. No se observa lesiones óseas traumáticas ni destructivas en esqueleto torácico.

Impresión:
Ateromatosis aorto-coronaria. Bocio difuso.